TOMOGRAFÍA COMPUTADA DE TÓRAX
HALLAZGOS: Vía aérea principal permeable. Impactaciones mucosas distales en el LSD. No se observa focos de condensación.. Material de sutura en la base pulmonar derecha. Líquido laminar pleural residual derecho. Trazas de enfisema centroacinar. Los nódulos pulmonares sólidos se controlan permanecen estables en número y tamaño, el mayor que en el segmento basal anteromedial del lóbulo inferior izquierdo, de 12 mm. Grandes vasos mediastínicos de calibre normal. Corazón de tamaño normal, no se observa derrame pericárdico. Tampoco se observaron adenopatías ni lesiones óseas de carácter agresivo.
IMPRESIÓN: Estabilidad de los nódulos pulmonares sólidos bilaterales.